DESCRIPCIÓN DE HALLAZGOS: Pulmones adecuadamente insuflados, tráquea y bronquios principales permeables. No se demostró nódulos pulmonares. Pequeñas atelectasias subsegmentarias bibasales. No observo lesiones óseas sospechosas. En el mediastino no hay adenopatías, aorta torácica de calibre normal con leve ateromatosis parietal. Arteria pulmonar de calibre normal. Corazón de tamaño normal. No hay derrame pericárdico. Mínimo derrame pleural izquierdo.
IMPRESIÓN DIAGNÓSTICA: Sin evidencias de extensión torácica de su enfermedad de base.